TC de tórax

Hallazgos:
Árbol tráqueo-bronquial principal permeable. Grandes vasos mediastínicos de trayecto y calibre normal. Abundantes placas calcificadas en las paredes aorticas. Insuflación pulmonar adecuada. Finas imágenes lineales de aspecto residual en el segmento apicoposterior del lóbulo superior izquierdo, en relación a suturas con corchetes metálicos. Cuatro nódulos menores de 4 mm de diámetro en ambos lóbulos superiores. No se observa derrame pleural. No se observa linfonodos mediastínicos aumentados de tamaño. Corazón de tamaño normal.

Impresión:
Cicatriz quirúrgica en el lobulo superior izquierdo. Pequeños nódulos pulmonares de naturaleza indeterminada. Ateromatosis cálcica aórtica.